Tomografía computada de tórax
Antecedentes: Tos crónica en estudio. Adenopatías mediastínicas en tomografía reciente. Obs etiología reflujo gastroesofágico. Se compara con estudio de hace 7 días.
Hallazgos: Árbol traqueo-bronquial principal permeable. Persiste el compromiso micronodular de distribución perilinfática de predominio en lóbulo superior derecho y lóbulo medio. Además persisten sin cambios los nódulos de hasta 9 mm en el lóbulo inferior izquierdo (imagen 227). No han aparecido focos de condensación ni nuevos nódulos. No se identifica derrame pleural ni pericárdico. Corazón de tamaño normal. Grandes vasos mediastínicos de trayecto y calibre normal. Múltiples adenopatías hiliares bilaterales simétricas, prevasculares, subaórticas y paratraqueales superiores e inferiores derechas sin cambios respecto estudio previo, la mayor subcarinal mide 22 mm en el eje menor. No han aparecido lesiones óseas en el tórax.
Impresión: Examen sin cambios significativos respecto estudio previo. El compromiso pulmonar micronodular perilinfático asociado a adenopatías plantea como primera posibilidad una sarcoidosis.